TC DE TÓRAX

HALLAZGOS:
Vía aérea principal permeable. Mínimo enfisema centrolobulillar bilateral. No se observa imágenes de condensación ni nódulos pulmonares mayores de 4 mm. Superficies pleurales y pericardio sin alteraciones. Corazón de tamaño normal. Grandes vasos mediastínicos de trayecto normal. Placa ateromatosa hipodensa en el origen de arteria subclavia izquierda que compromete aproximadamente un 50% del diámetro el lumen. No se observa linfonodos mediastínicos aumentados de tamaño. Esqueleto torácico sin lesiones traumáticas ni infiltrativas evidentes.

IMPRESIÓN DIAGNÓSTICA:
Mínimo enfisema pulmonar. Ateromatosis del origen de la arteria subclavia izquierda.